HALLAZGOS:
Árbol tráqueo-bronquial principal permeable. Grandes vasos mediastínicos de trayecto y calibre normal. Pulmones bien insuflados, sin imágenes de condensación. Nódulo sólido de 4 mm en el segmento superior del lóbulo inferior derecho No se observa derrame pleural. No se observa linfonodos mediastínicos aumentados de tamaño. Nódulo tiroideo izquierdo de 5 mm, calcificado. Remanente tímico anterior. Corazón de tamaño normal.

IMPRESIÓN:
Nódulo sólido pulmonar derecho inespecífico. Nódulo calcificado tiroideo izquierdo.